Tomografía computada de tórax

Hallazgos:
Árbol traqueo-bronquial principal permeable. Respecto a tomografía previa a abdomen se han agregado focos de atenuación en vidrio esmerilado que comprometen ambos lóbulos superiores, de distribución peribroncovascular, que se extienden a la periferia. Se observa un foco de relleno alveolar pequeño rodeado de vidrio esmerilado en la periferia del segmento posterior del lóbulo superior derecho, contacta la cisura mayor. No se observa nódulos sospechosos. Moderado derrame pleural bilateral. Atelectasias parciales de los lóbulos inferiores y del lóbulo medio. Corazón de tamaño normal. Pericardio sin alteraciones. Grandes vasos mediastínicos de trayecto y calibre normales. No se observa linfonodos mediastínicos aumentados de tamaño. Esqueleto torácico sin evidencia lesiones traumáticas ni destructivas. Cambios degenerativos multisegmentarios. Signos de daño hepático crónico con hipertensión portal y moderada ascitis; sin cambios.

Impresión diagnóstica:
Aparición de focos de vidrio esmerilado en lóbulos superiores, considerar en el diagnóstico diferencial origen inflamatorio. Parece menos probable hemorragia alveolar. Derrame pleural bilateral.